Tomografía computada de tórax

Hallazgos:
Árbol traqueo-bronquial principal permeable. Extenso compromiso pulmonar bilateral tanto periférico como peribroncovascular, caracterizado por vidrio esmerilado y condensación, el vidrio esmerilado predomina en regiones anteriores y superiores y las condensaciones hacia posterior y en las bases. No se identifican nódulos sospechosos. Superficies pleurales y pericardio sin alteraciones. Corazón de tamaño normal. Grandes vasos mediastínicos de trayecto y calibre normales. No se identifican linfonodos mediastínicos mayores 10 mm. Esqueleto torácico sin lesiones de aspecto agresivo. Pequeña hernia hiatal por deslizamiento. En los cortes visibles del abdomen, se identifica disminución difusa de la densidad hepática.

Impresión:
Compromiso parenquimatoso pulmonar bilateral multifocal altamente sugerentes de neumopatía COVID 19. Pequeña hernia hiatal. Esteatosis hepática.